Informe de TC de tórax
Antecedentes clínicos: Lipodermoesclerosis de las piernas, Obs síndrome paraneoplásico, artritis reumatoide seronegativa en tratamiento. Se cuenta con examen de 2013.
Descripción de hallazgos: Vía aérea principal permeable. Leve engrosamiento difuso de las paredes bronquiales. No se observa condensaciones ni nódulos de carácter sospechoso. Bandas atelectásicas en todos los lóbulos pulmonares. Superficie pleural sin derrame. Grandes vasos mediastínicos permeables y de calibre normal. Calcificaciones parietales en aorta descendente. Corazón de tamaño normal. No se observa derrame pericárdico. Calcificaciones en arterias coronarias. No se observaron adenopatías. Sin lesiones óseas de carácter agresivo. Cambios degenerativos en columna vertebral. Exostosis del aspecto posterior de la sexta costilla izquierda, de aspecto agresivo, puede corresponder a un osteocondroma.
Impresión diagnóstica: Ateromatosis aórtica y coronaria.